HALLAZGOS: Árbol traqueo-bronquial principal permeable. Tubo endotraqueal a 31 mm de la carina. Atelectasia parcial de los lóbulos inferiores, se ha resuelto la condensación basal derecha. Enfisema pulmonar severo bilateral sin cambios. Leve derrame pleural bilateral. Corazón de tamaño normal. Pericardio sin alteraciones. La vena yugular interna izquierda es de muy pequeño calibre, lo que puede traducir trombosis crónica. Restantes vasos mediastínicos de trayecto y calibre normales. Extensas calcificaciones aorta coronarias. No se observan linfonodos mediastínicos aumentados de tamaño. Sonda enteral avanzada a estómago. Catéter yugular derecho con extremo distal en vena cava superior. El resto del examen no muestra nuevos hallazgos ni presenta cambios de relevancia para consignar.
IMPRESIÓN DIAGNÓSTICA: Derrame pleural bilateral leve. Atelectasias bibasales. Resto sin cambios significativos.